Tomografía computada de tórax
Hallazgos: Árbol traqueo-bronquial principal permeable. No se observan focos de condensación. Pequeño nódulo pulmonar de 2 mm en segmento anterior del lóbulo superior izquierdo. Superficies pleurales y pericardio sin alteraciones. Corazón de tamaño normal. Grandes vasos mediastínicos de trayecto normal. Saliente de perfil sacular izquierda de 4 mm en el arco aórtico. Linfonodos mediastínicos menores de 10 mm, varios calcificados. Esqueleto torácico sin lesiones.
Impresión diagnóstica: Pequeño aneurisma sacular del arco aórtico. Resto del examen sin hallazgos significativos.